TC DE TÓRAX

HALLAZGOS:
Árbol traqueo-bronquial principal permeable. Pulmones poco insuflados, en el segmento basal posterior del lóbulo inferior izquierdo se observan imágenes en vidrio esmerilado confluentes, asociado a bronquiectasias varicosas. No se observan imágenes de condensación ni nódulos mayores a 6 mm. Bandas atelectásicas subsegmentarias en ambas bases. No se observa derrame pleural ni pericárdico. Corazón de tamaño normal. Grandes vasos mediastínicos de trayecto normal. Múltiples placas de ateroma calcificadas en tronco braquiocefálico. Aorta elongada con múltiples placas parietales calcificadas en sus porciones visibles, en la arteria mesentérica superior, ambas arterias renales y en coronarias. A nivel infrarrenal se observa dilatación aneurismática de 22 mm. No se observan linfonodos mediastínicos aumentados de tamaño. Esqueleto torácico con cambios degenerativos multisegmentarios y osteocondrosis intervertebral. El cuerpo vertebral de T10 es de morfología bicóncava, sugerente fractura por insuficiencia, en su interior presenta tenido gaseoso, que podría estar en contexto de osteonecrosis de Kummel. No se identifican fracturas costales. Nódulo hipodenso en lóbulo tiroideo izquierdo de 6 mm. Riñones de tamaño normal, el derecho presenta un nódulo hiperdenso de 26 mm

IMPRESIÓN:
Focos de vidrio esmerilado basales izquierdos asociado a engrosamiento de las paredes bronquiales y contenido mucoso endoluminal de predominio de lo lóbulos inferiores posiblemente contexto inflamatorio - infeccioso. Bronquiectasias basales izquierdas.. Ateromatosis aortocoronaria. Dilatación aneurismática en la porción distal visible de la aorta abdominal. Fractura por insuficiencia de el cuerpo vertebral de T10, con imagen aérea que podría estar en contexto de osteonecrosis. Nódulo renal derecho hiperdenso. Nódulo tiroideo izquierdo hipodenso, se sugiere estudio dirigido.